INFORME DE TC DE TÓRAX
HALLAZGOS: Aorta torácica levemente elongada con algunas placas ateromatosas parcialmente calcificadas en el arco aórtico y aorta descendente, las cuales presentan superficie algo irregular, asociado a pequeña úlcera de 4 mm en el tercio medio de la aorta descendente. Se identifica una dilatación aneurismática sacular en el aspecto lateral del arco aórtico, a la altura del origen de la arteria subclavia izquierda. Tiene un cuello de 12 mm y saco de 22 x 13 mm, es de paredes levemente irregulares y se encuentra parcialmente trombosado, sin cambios significativos respecto a estudio previo. Los restantes segmentos de la aorta torácica son de calibre normal, no identificando imágenes sugerentes de flap de disección ni hematoma intramurales. Medidas de aorta y raíz: Segmento Medida (mm) Porción sinusal 27 x 29 x 27 Unión sino-tubular 26 Aorta ascendente proximal 26 Aorta ascendente distal 26 Arco aórtico transverso 24 Aorta descendente proximal 22 Aorta descendente distal 20 Como variante anatómica se identifica el origen de la arteria carótida común izquierda a partir del tronco braquiocefálico. troncos supraaórticos permeables, tortuosos, sin estenosis significativa. No se identifica flaps de disección. Vasos coronarios permeables en sus segmentos evaluables. Tronco de la arteria pulmonar de 27 mm de diámetro. Corazón de tamaño aumentado a expensas de la dilatación de las cámaras cardiacas derechas, ya visible en estudio previo. No se observan linfonodos mediastínicos aumentados de tamaño. Superficies pleurales y pericardio sin alteraciones. Bronquiectasias bibasales, sin cambios. Estabilidad del nódulo pulmonar sólido en el lóbulo medio, mide 6 mm (imagen 175). No han aparecido nuevos nódulos. Atelectasias subsegmentarias basales, sin cambios. No se identifican imágenes de condensación. Esqueleto torácico sin lesiones traumáticas ni destructivas evidentes. Bocio con nódulos tiroideos bilaterales. Vía biliar de calibre aumentado, mide 13 mm, sin un factor obstructivo evidente. Quistes renales bilaterales. Incidentalmente se observa foramen oval permeable.
IMPRESIÓN DIAGNÓSTICA: Aneurisma sacular parcialmente trombosado del arco aórtico, de similar tamaño respecto a estudio previo, podría corresponder a secuelas de úlcera penetrante. Ateromatosis aórtica. Cardiomegalia. Foramen oval permeable. Nódulo pulmonar de naturaleza indeterminada, sin cambios. Bronquiectasias bibasales. Nódulos tiroideos. Bocio. Vía biliar de calibre aumentado, sin un factor obstructivo evidente. Quiste renales bilaterales.